INFORME DE TC DE TÓRAX

HALLAZGOS:
Se logra adecuada opacificación de la arteria pulmonar y sus ramas. No se observan defectos de llene endovasculares en el árbol arterial pulmonar. Tronco de la arteria pulmonar de 29 mm de diámetro. Relación VD/VI < 1. Ambos valores en rango normal. Aorta ascendente levemente dilatada, mide 41 mm. Aorta descendente de calibre normal, mide 28 mm. Calcificaciones parietales aorticas. Vena ácigos y hemiácigos prominente. No se observan infonodos mediastínicos, hiliares ni parietales aumentados de tamaño. Corazón de tamaño normal. Superficies pleurales y pericardio sin alteraciones. Árbol traqueo-bronquial principal permeable. Leve engrosamiento de septos interlobulillares basales derechos, inespecificos. Nódulo calcificado de 4 mm. en segmento anteromedial izquierdo, sin cambios. Hernia de Bochdalek derecha, presente en estudios previos. Nódulo tiroídeo izquierdo de 19 mm, sin cambios. Signos de segmentectomía hepática. Vena cava inferior retrohepática

IMPRESIÓN:
Examen sin signos de tromboembolismo pulmonar. Aorta ascendente levemente dilatada. Nodulo pulmonar calcificado, hernia de Bochladek derecha y nódulo tiroídeo izquierdo, sin cambios. Signos de segmentectomía hepática. Vena cava inferior retrohepática.